INFORME DE TC DE TÓRAX
HALLAZGOS: Tráquea y bronquios principales permeables. Engrosamiento bronquial en las regiones centrales con aspecto de cambios inflamatorios. Escasas imágenes de enfisema centrolobulillar visible en las regiones superiores de ambos pulmones asociado a pequeñas bulas apicales. Granuloma calcificado en el lóbulo superior derecho y otro en el lóbulo superior izquierdo. Pequeño nódulo de 5 mm en el lóbulo medio. Grandes vasos de configuración y calibre conservado. Ateromatosis aórtica y de arterias coronarias. Corazón de tamaño normal. No se observan linfonodos hiliares o mediastínicos aumentados de tamaño. Superficies pleurales normales. Glándulas suprarrenales sin alteración.
IMPRESIÓN DIAGNÓSTICA: Pequeño nódulo pulmonar de aspecto tomográfico indeterminado. Enfisema pulmonar. Ateromatosis aórtica y de arterias coronarias.